Tomografía computada de tórax
Hallazgos: Árbol traqueo-bronquial principal permeable. Engrosamiento bronquial bilateral, mayor en el pulmón derecho. Opacidad nodular en vidrio esmerilado en el segmento ápico-posterior del lóbulo superior izquierdo de 11 mm de diámetro (imagen 58). No se observa focos de condensación. No se observa derrame pleural ni neumotórax. Corazón de tamaño normal. No se observa derrame pericárdico. Grandes vasos mediastínicos de calibre y trayecto normales. Ateromatosis aórtica parcialmente calcificada, de las coronarias y del origen de los vasos supraaórticos. Signos de cirugía de revascularización miocárdica. No se observa linfonodos mediastínicos ni hiliares aumentados de tamaño. Suturas de esternotomía bien ubicadas indemnes. Esqueleto torácico sin lesiones óseas traumáticas ni destructivas. Cambios degenerativos de la columna dorso-lumbar.
Impresión: Nódulo en vidrio esmerilado en el lóbulo superior izquierdo. Controlar en 3 meses. Ateromatosis aortocoronaria.